TC de tórax
Descripción de hallazgos: Tronco venoso braquiocefálico levemente disminuida de calibre, hasta la confluencia con la subclavia derecha sugerente de trombosis crónica ya presente en estudio previo. Venas yugular interna derecha de muy pequeño calibre, con paso filiforme del contraste y oclusión distal secundario a una trombosis crónica. Vena yugular interna izquierda y disminuida de calibre en el tercio distal, menor de 50%. La vena subclavia izquierda y la vena innominada también levemente disminuidas de calibre, presentan algunas calcificaciones en su espesor, compatibles con trombo crónico. Disminución de calibre moderado en la vena cava superior proximal y distal Aorta torácica de calibre y trayecto conservados en todos sus segmentos, presenta un calibre máximo de 38 mm a nivel de la aorta ascendente tubular. No han aparecido áreas de estenosis significativa, flaps de disección ni imágenes sugerentes de hematomas intramurales en el segmento torácico. Presenta moderada cantidad de placas ateromatosas hipodensas parcialmente calcificadas en aorta y troncos supraaórticos, de similar cuantía. Troncos supraaórticos de configuración habitual, con placas ateromatosas algo mayores en origen de la arteria subclavia izquierda. Tronco de la arteria pulmonar de 30 mm de diámetro, con relación arteria pulmonar / aorta menor de 1. Corazón de tamaño normal. Calcificaciones en el plano valvular aórtico. Extensas calcificaciones en vasos coronarios. No se observan linfonodos mediastínicos mayores de 10 mm. Superficies pleurales y pericardio sin alteraciones. Tráquea y bronquios principales permeable. Ha aparecido opacidades focales vidrio esmerilado bilaterales, la mayor de ellas en el segmento posterior del lóbulo superior derecho, de 36 x 39 x 34 mm en sus diámetros máximos y que retrae levemente la cisura menor. Persisten sin variación significativa las opacidades reticulares bilaterales de distribución predominante basal subpleural, mayor cuantía a derecha, asociadas a tenue vidrio esmerilado adyacente al retículo. No han aparecido panalización. El nódulo pulmonar de contornos lobulados del lóbulo inferior izquierdo de 22 mm (imagen 201) no muestra cambios significativos de tamaño (hamartoma). Acuñamiento anterior de vértebras dorsales medias, con aspecto de fracturas antiguas, sin cambios. No han aparecido lesiones expectoración.
Impresión: Signos de oclusión distal en la vena yugular interna derecha. Estenosis moderada de la vena cava superior. Leve estenosis del tronco venoso braquiocefálico, vena yugular interna izquierda y subclavia izquierda. Moderada ateromatosis aórtica, de troncos supraaórticos en su segmento torácico y de los vasos coronarios, sin cambios significativos. Aparición de opacidades en vidrio esmerilado bilaterales, posiblemente de origen inflamatorio. Se sugiere control. Enfermedad pulmonar intersticial difusa estable.